TC DE TÓRAX
ANTECEDENTES CLÍNICOS: Mieloma múltiple. Sospecha de fractura costal derecha.
HALLAZGOS: Tráquea y bronquios permeables. No se observan focos de condensación ni nódulos sospechosos. Banda atelectásicas subsegmentarias basales. Opacidades hipoventilatorias posteriores bilaterales. No se observan derrame pleural. Aorta torácica y arteria pulmonar de calibre conservado. Placas de calcio en la pared aórtica. Corazón de tamaño normal. Leve derrame pericárdico. No se observan adenopatías hiliares o mediastínicas. Osteopenia y lesiones óseas líticas concordante con el antecedente clínico de mieloma. Fractura del aspecto posterior de la décima costilla derecha con leve desplazamiento. No se observa aumento de partes blandas o colecciones.
IMPRESIÓN: Fractura de la décima costilla derecha. Lesiones óseas líticas concordantes con el diagnóstico clínico. Leve derrame pericárdico.